INFORME DE TC DE TÓRAX
HALLAZGOS: Arbol tráqueo bronquial principal permeable. Persiste un foco de condensación periférico rodeado de vidrio esmerilado en los segmentos basales anteromedial y lateral del lóbulo inferior izquierdo, levemente de mayor tamaño respecto a examen anterior. Se asocia a una banda atelectásica, sin cambios. Nódulos pulmonares bilaterales menores de 4 mm., sin cambios respecto a examen previo. Dos nódulos subpleurales izquierdos de 8 mm, adyacentes a la cisura menor, sin cambios. Se han hecho evidentes un nódulo basal posterior de 8 mm y otro de 11 mm del segmento basal lateral del LII, no comparables, ya que dichos segmentos previamente se encontraban atelectásicos. Persisten adenopatías prevasculares, paratraqueales inferiores bilaterales, sub-aórticas, subcarinales y de hilios pulmonares, de hasta 13 mm de diámetro mayor, varias de leve menor tamaño que en estudio previo, a modo de ejemplo, una adenopatía hiliar izquierda de 13 mm actualmente mide 10 mm. Corazón de tamaño normal. Grandes vasos mediastínicos de trayecto y calibre conservado. No se observa derrame pleural ni pericárdico. Se ha resuelto el neumotórax izquierdo. Esqueleto sin lesiones destructivas.
IMPRESIÓN DIAGNÓSTICA: Leve disminución de tamaño de algunas adenopatías mediastínicas e hiliares y leve aumento de tamaño del foco de condensación basal izquierdo. Nódulos pulmonares bilaterales, la mayoría estables en tamaño.